Hallazgos:
Aorta torácica elongada, de calibre conservado en todos sus segmentos. En el arco aórtico, posterior a la emergencia de la arteria subclavia izquierda, se identifica contenido hipodenso intramural, que en el estudio no contrastado se identifica discretamente de mayor densidad, sugerente de un hematoma, con una saliente de perfil por el aspecto lateral derecho de la aorta torácica descendente, a nivel de T10, que impresiona corresponder a un aneurisma sacular con cuello de 25 mm. Medidas de la aorta: Segmento Medida (mm) Anillo valvular aórtico 24 Porción sinusal 36 Unión sino-tubular 29 Aorta ascendente proximal 26 Aorta ascendente distal 37 Arco aórtico transverso 31 Arco aórtico distal 29 Istmo 28 Aorta descendente 29 Aorta a la altura del tronco celíaco 24 Aorta a la altura de la arteria mesentérica superior 22 Tronco de la arteria pulmonar de 29 mm de diámetro. Corazón de tamaño normal. Ateromatosis coronaria. Linfonodos mediastínicos de tamaño normal. Leve derrame pleural bilateral. Pericardio sin alteraciones. Árbol traqueo-bronquial principal permeable. Atelectasias pasivas bibasales, mayor izquierda. Bandas atelectásicas bilaterales. No se observan nódulos mayores de 6 mm. Esqueleto torácico sin lesiones. Incidentalmente se identifica nódulo tiroideo izquierdo.

Impresión diagnóstica:
Signos de hematoma intramural Standford B con aneurisma sacular de la aporta descendente. Ateromatosis coronaria. Leve derrame pleural bilateral con atelectasias pasivas bibasales. Nódulo tiroideo izquierdo.